INFORME DE TC DE TÓRAX

DESCRIPCIÓN DE HALLAZGOS:
Corazón y grandes vasos mediastínicos de calibre normal. Marcada tortuosidad los troncos supraaórticos. No observo derrame pleural ni pericárdico. Tráquea y bronquios principales permeables, parénquima pulmonar parcialmente insuflados, vía aérea central permeable. Pulmones poco insuflados, presentando en el segmento anterior de lóbulo superior derecho dos nódulos adyacentes de 5 mm (imagen 114). Pequeña opacidades mal delimitadas en el segmento anterior del lóbulo superior derecho. Leve ateromatosis cálcica las paredes aórticas.

IMPRESIÓN:
Pequeños nódulos pulmonares de naturaleza indeterminada. Ateromatosis cálcica aórtica y coronaria.